HALLAZGOS: Vía aérea principal permeable. Marcada alteración del parénquima pulmonar, con extenso panal de predominio basal y periférico, con signos de fibrosis, con escaso vidrio esmerilado, sin cambios significativos respecto a estudio previo. No se observa focos de condensación. Superficies pleurales y pericárdica sin alteraciones. No se observa derrame pleural. Corazón de tamaño normal. Calcificaciones en arterias coronarias. Vasos mediastínicos de trayecto y calibre normales. Calcificaciones en pared aórtica y en troncos supraaórticos. Linfonodos mediastínicos menores de 10 mm. No se observan lesiones destructivas de esqueleto torácico.
IMPRESIÓN DIAGNÓSTICA: Enfermedad pulmonar insterticial difusa fibrosa con patrón de UIP, sin cambios significativos respecto a estudio previo. Ateromatosis aortocoronaria y de troncos supraaórticos.